Informe de TC de tórax
Descripción de hallazgos: Árbol traqueo-bronquial principal permeable. Pulmones adecuadamente insuflados. Se observa imágenes nodulares múltiples de distribución aleatoria, de hasta 8-9 mm, en ambos campos pulmonares. En el segmento superior del lóbulo de inferior derecho se observa imagen nodular irregular de 18 mm y en el segmento lingular medial de 12 mm, que en comparación a informe previo (externo) son de menor tamaño. Superficies pleurales y pericardio sin alteraciones. Corazón de tamaño normal. Grandes vasos mediastínicos de trayecto y calibre normales. Vía venosa en vena cava superior. No se observan linfonodos mediastínicos aumentados de tamaño. Linfonodos hiliares derecho levemente aumentados de tamaño. Esqueleto torácico sin lesiones traumáticas ni infiltrativas evidentes.
Impresión: Metástasis pulmonares de leve menor tamaño según informe de tomografía anterior.